HALLAZGOS:
Artefacto por movimiento respiratorio, que degrada la calidad de imagen. Vía aérea principal permeable, con algunas secreciones en el lumen de la tráquea. No se observa focos de condensación. Bandas atelectásicas basales derechas. Moderado enfisema pulmonar paraseptal, con bulas apicales derechas de hasta 22 mm. Pequeño nódulo pulmonar periférico en segmento apical del lóbulo superior derecho de 5 mm. Derrame pleural laminar bilateral. Grandes vasos mediastínicos de calibre conservado. Calcificaciones parietales aórticas. Corazón de tamaño conservado. No se observa derrame pericárdico. Linfonodos mediastínicos de tamaño normal. Esqueleto torácico sin lesiones infiltrativas.

IMPRESIÓN DIAGNÓSTICA:
Pequeño nódulo pulmonar de lóbulo superior derecho, de naturaleza indeterminada. Enfisema pulmonar. Ateromatosis aórtica. Derrame pleural laminar bilateral.